TC de tórax
Hallazgos: Han aumentado de tamaño los nódulos pulmonares pre existentes. Nódulo de 31 mm en el segmento anterior del lóbulo superior derecho (medía 15 mm). Nódulo de 8 mm en el segmento anterior del lobulo superior derecho (medía 4 mm) Nódulo de 10 mm en el segmento apical del lóbulo superior derecho (medía 4 mm ) Nódulo de 7 mm en el segmento apical del lobulo superior derecho (medía 3,6 mm). Nódulo de 4,6 mm en el segmento apical del lobulo superior derecho (media 2 mm). Nódulo de 16 mm en el segmento basal medial del lobulo inferior derecho (media 4,4 mm). Nódulo periférico de 5 mm con centro hipodenso en el segmento basal lateral del lobulo inferior derecho (no visible en examen previo). Nódulo de 3,5 mm. de diámetro en el segmento basal anteromedial del lóbulo inferior izquierdo (no visible en examen previo). Nódulo de 4,5 mm. de diámetro en la periferia del segmento anterior del lóbulo superior derecho (no era visible en examen previo). Nódulo de 3,6 mm en el lóbulo medio (no visible en examen previo). Catéter de quimioterapia con su extremo distal en vena cava superior.